Tomografía computada de tórax
Descripción de hallazgos: Arbol traqueo-bronquial principal permeable. Pulmones adecuadamente insuflados, sin imágenes de condensación ni nódulos. Superficies pleurales y pericardio sin alteraciones. Corazón de tamaño normal. No se observan linfonodos mediastínicos ni hiliares aumentados de tamaño. Adenopatía supraclavicular izquierda de 13 mm en su eje menor. Grandes vasos mediastínicos de calibre normal, permeables. No observo lesiones óseas de aspecto agresivo.
Impresión diagnóstica: Adenopatía supraclavicular izquierda de aspecto inespecífico.